TC de tórax
Hallazgos: Se logra buen contraste a nivel del tronco de la arteria pulmonar y regular opacificación a nivel de ramas subsegmentarias. No se observan defectos de llene sugerentes de trombos. Arteria pulmonar a nivel de la bifurcación levemente aumentada de calibre, mide 30 mm. Cámaras cardiacas de tamaño normal, sin desviación de septo, relación VD/VI menor a 1. Árbol tráqueo-bronquial principal permeable. Densidad de partes blandas en pared lateral derecha, compatible con secreciones mucosas. Grandes vasos mediastínicos de trayecto y calibre normal. Calcificación de arteria coronaria izquierda y aorta descendente. Pulmones hipoinsuflados, presenta focos de condensación atelectásica ubicados en ambos lóbulos inferiores. Aumento del intersticio axial peribroncovascular asociado a opacidades periféricas en vidrio esmerilado y engrosamiento septal bilateral. Leve derrame pleural mayor a derecha. Linfonodos mediastínicos normales. Corazón aumentado de tamaño.
Impresión diagnóstica: Examen negativo para tromboembolismo pulmonar. Condensación atelectásica de ambos lóbulos inferiores. Engrosamiento intersticial peribroncovascular que puede estar en contexto de congestión cardíaca. Leve derrame pleural bilateral mayor a derecha.